Descripción de hallazgos:
Tráquea y bronquios principales permeables, con algunas secreciones en el lumen de la tráquea. Leve engrosamiento de las paredes bronquiales bilateral. Opacidades en vidrio esmerilado y densidades centrolobulillares pulmonares bilaterales de predominio central, algunas parcialmente confluentes, asociadas a algunas áreas de relleno alveolar en el segmento superior del lóbulo inferior izquierdo y en la periferia del lóbulo medio. Algunos nódulos pulmonares bilaterales, el mayor de 4 mm en la periferia del lóbulo inferior derecho. No se observa derrame pleural ni neumotórax. Grandes vasos mediastínicos de calibre y trayecto conservados, con algunas placas de ateroma parietales aórticas. Corazón globalmente aumentado de tamaño. Calcificaciones en arterias coronarias e imágenes de stent en circulación coronaria izquierda. Linfonodos mediastínicos de tamaño normal. Pequeña hernia hiatal por deslizamiento. Dispositivo marcapasos en pared torácica anterior izquierda con electrodos con extremos en aurícula y ventrículo derechos. Leve ascenso del hemidiafragma derecho. Pequeña hernia diafragmática posterior bilateral con contenido adiposo.

Impresión diagnóstica:
Opacidades en vidrio esmerilado y centros lobulillares pulmonares bilaterales asociado a algunas áreas de relleno alveolar, que impresionan de naturaleza inflamatoria-infecciosa. Cardiomegalia. Ateromatosis cálcica aórtica y arterias coronarias. Pequeños nódulos pulmonares bilaterales de naturaleza indeterminada.